TC de tórax

Descripción de hallazgos:
Vía aérea principal permeable. Pulmones bien insuflados sin imágenes de atelectasia o condensación ni nódulos sospechosos. Superficies pleurales y pericardio sin alteraciones. Grandes vasos mediastínicos de calibre y trayecto normal. Corazón de tamaño normal. No se observan linfonodos mediastínicos aumentados de tamaño. Fracturas de los arcos costales anteriores izquierdos tercero, cuarto, quinto y sexto cercanos a la unión costo-condral, sin desplazamientos significativos y con signos iniciales de consolidación. Disminución de altura e irregularidad de las plataformas vertebrales de los cuerpos de T8, T9 y T10, con acuñamiento de los cuerpos T8 y T10, nódulos de Schmorl en columna dorsal y disminución de altura de algunos discos vertebrales, como cambios de aspecto degenerativo.

Impresión:
Fracturas costales izquierdas (del 3ª al 6º arco anterior), sin desplazamiento significativo y con signos iniciales de consolidación. Cambios descritos de la columna dorsal , mayores en relación a los cuerpos vertebrales de T8, T9 y T10, que impresiona de etiología degenerativa.